Tomografía computada de tórax
Antecedentes clínicos de tabaquismo crónico. Se dispone tomografía del 10 de mayo del 2018 para comparar. Hallazgos. Tráquea y bronquios de calibre normal, permeables. Leve enfisema centrolobulillar y paraseptal. Persisten nódulos bilaterales de hasta 3 mm en língula, que no han variado de tamaño respecto del control previo. No se han agregado áreas de condensación. No se observa derrame pleural. Corazón de tamaño normal. Arteria pulmonar de calibre conservado. Ateromatosis parcialmente calcificada aórtica y de tronco supraaórticos, sin variación. No se identifica adenopatías en el mediastino. No se han agregado lesiones óseas destructivas. Pequeño lipoma subescapular intramuscular derecho de 10 mm sin cambios. Glándula tiroides heterogénea, con nódulos hipodensos bilaterales. Nódulo suprarrenal izquierdo sólido de 21 mm, sin cambios.
Impresión: Enfisema pulmonar. Pequeños nódulos pulmonares sin cambios. Ateromatosis aórtica. Nódulo suprarrenal izquierdo, estable.